Tomografía computada de tórax
Descripción de hallazgos: Árbol traqueo-bronquial principal permeable. Escasas secreciones en tráquea y bronquio fuente izquierdo. El pequeño nódulo pulmonar peribronquiolar del segmento basal lateral del lóbulo inferior derecho no muestra cambios. No han aparecido nuevos nódulos pulmonares. Resolución de las opacidades centrolobulillares peribronquiolares del segmento basal posterior del lóbulo inferior izquierdo. No se observa derrame pleural. Corazón de tamaño normal. Pericardio sin alteraciones. Grandes vasos mediastínicos de trayecto y calibre normales. No se observan linfonodos mediastínicos mayores de 10 mm. Esqueleto torácico sin lesiones traumáticas ni destructivas evidentes. Cambios degenerativos en columna dorsal. Reservorio de quimioterapia en región pectoral derecha, con extremo distal del catéter en vena cava superior.
Impresión: Pequeño nódulo pulmonar basal derecho, sin cambios.